Hallazgos:
Se obtuvo regular opacificación del territorio arterial pulmonar con la inyección del medio de contraste debido a la contextura del paciente. El tronco de la arteria pulmonar es de calibre dentro de límites normales (28 mm). No se observa defectos de llene en las ramas intrapulmonares. Aorta torácica de calibre normal, permeables y sin alteraciones parietales. Corazón de tamaño normal sin dilatación del ventrículo derecho. No hay adenopatías mediastínicas hiliares ni supraclaviculares. No observo derrame pleural. Pulmones bien insuflados, múltiples nódulos subpleurales menores de 4 mm en lóbulos superiores en ambos campos pulmonares.

Impresión diagnóstica:
Sin evidencias de tromboembolismo. Pequeños nódulos pulmonares inespecíficos, podrían corresponder a linfonodos.